Hallazgos:
Árbol traqueo-bronquial principal permeable. Pulmones sin imágenes de condensación ni nódulos sospechosos. Pequeños granulomas calcificados, sin cambios. Nódulo pulmonar en el lóbulo medio pericisural poligonal (imagen 160), con aspecto de linfonodo intrapulmonar, sin cambios. Superficies pleurales y pericardio sin alteraciones. Corazón de tamaño normal. Grandes vasos mediastínicos de calibre normal, elongados. No se observan linfonodos mediastínicos aumentados de tamaño. Esqueleto torácico sin lesiones. Leve aumento de tamaño difuso de la glándula tiroides.

Impresión diagnóstica:
Examen sin evidencias de metástasis pulmonares. Bocio leve.